Descripción de hallazgos:
Examen limitado por artefacto de movimiento respiratorio. Se logra adecuada opacificación de la arteria pulmonar, la que es de calibre normal a nivel de su tronco principal, mide 28mm. Imagen sospechosa de trombo en la rama subsegmentaria del segmento basal anterior del lóbulo inferior derecho. No se identifica otros defectos de llene endoluminales sugerentes de trombos. Tráquea y bronquios principales permeables. Aumento difuso de la densidad de ambos campos pulmonares, caracterizado por areas de atenuación en vidrio esmerilado mezcladas con focos de condensación. En algunas zonas (particularmente lobulos inferiores), este compromiso se asocia a imágenes sugerentes de fibrosis (retículo y bronquioloectasias por tracción). En ambos pulmones se observa además algunas imágenes de bulas y enfisema centrolobulillar. Ateromatosis aórtica y de tronco supraaórticos. Linfonodos mediastínicos de tamaño dentro de límites normales. No se observa derrame pleural ni neumotorax. Corazón aumentado de tamaño a expensas de camaras derechas. Hernia hiatal por deslizamiento.

Impresión:
Imagen sospechosa de tromboembolismo subsegmentario en el lóbulo inferior derecho. Enfermedad pulmonar difusa con opacidades en vidrio esmerilado, condensación y zonas de fibrosis. Considerar entre los diagnósticos diferenciales exacerbación de su enfermedad pulmonar de base versus infección por germen oportunista.